INFORME DE TC DE TÓRAX
HALLAZGOS: Arbol traquebronquial principal permeable. Grandes vasos mediastínicos de calibre y trayecto normales. Pulmones regularmente insuflados, no se observan focos de condensación. Escasas opacidades nodulares centrolobulillares en vidrio esmerilado en el segmento superior del LID Nódulo de 6 mm ubicado en segmento apicoposterior del LSI. No se observa derrame pleural ni neumotórax. Linfonodos mediastínicos de tamaño normal. Corazón de tamaño normal. Ateromatosis cálcica de la aorta y de arterias coronarias. Nódulo tiroideo izquierdo de 20 mm. Esófago distendido, con gas en su interior
IMPRESIÓN: Pequeño foco de aspecto inflamatorio en el segmento superior del LID. Nódulos pulmonar izquierdo de naturaleza indeterminada. Ateromatosis aórtica y de arterias coronarias. Nódulo tiroideo izquierdo.